Informe de TC de tórax
Hallazgos: Árbol tráqueo-bronquial principal permeable. No se observa focos de condensación. Banda parenquimatosa retráctil parcialmente calcificada en el segmento apical del LSD, con algunos bordes espiculados. Atelectasia linear a nivel de receso costofrénico lateral izquierdo. Pleura sin alteraciones. Grandes vasos mediastínicos de trayecto normal. Arteria pulmonar aumentada de calibre, mide 34 mm. Ateromatosis cálcica de vasos supraaórticos y aorta descendente. No se observa linfonodos mediastínicos aumentados de tamaño. Corazón globalmente aumentado de tamaño . moderado derrame pericárdico. Marcapasos unicameral , con extremo distal del electrodo a nivel del ventrículo izquierdo. Escoliosis dorsal con desviación a derecha. Fenómenos degenerativos de columna dorsal. No se observan lesiones traumáticas ni infiltrativas del esqueleto óseo torácico.
Impresión diagnóstica: Cardiomegalia global. Moderado derrame pericárdico. Signos de hipertensión pulmonar. Banda parenquimatosa del lóbulo superior derecho de aspecto cicatricial, dada la presencia de bordes espiculados se sugiere controlar.